Tomografía computada de tórax
Hallazgos: Árbol tráqueo-bronquial principal permeable. Pulmones hipoinsuflados, sin imágenes de condensación ni nódulos sospechosos. Bandas atelectásicas bibasales. Grandes vasos mediastínicos de trayecto y calibre normal. En este estudio no dirigido, no hay evidencias de tromboembolismo pulmonar. No se observa linfonodos mediastínicos aumentados de tamaño. No se observa derrame pleural. Corazón de tamaño normal. No se aprecian lesiones óseas destructivas. En las zonas visibles del abdomen se aprecia una masa dependiente del riñón izquierdo, concordante con diagnóstico de referencia.
Impresión diagnóstica: Examen sin evidencias de diseminación torácica. Bandas atelectásicas bibasales.